Informe de TC de tórax
Hallazgos: Árbol traqueo-bronquial principal permeable. En el lóbulo inferior izquierdo, comprometiendo segmentos superior y basales posterior y lateral, se observa masa de aspecto neoplásico de 50mm asociado a engrosamiento intersticial, con nódulos perilinfaticos , además de nódulos subsolidos en la periferia del lóbulo superior izquierdo de hasta 6 mm Se observan múltiples adenopatías mediastínicas e hilares izquierdas de hasta 29 mm de diámetro menor , en el hilio izquierdo, conformándose un conglomerado..Linfoadenopatía hiliar derecha de 17mm. Leve derrame pleural izquierdo. No se observa derrame pleural a derecha. Corazón de tamaño normal.Leve cantidad de derrame pericárdico. Grandes vasos mediastínicos de trayecto y calibre normales. Esqueleto torácico sin lesiones traumáticas ni infiltrativas evidentes. Se observan varias imágenes hipodensas en ambos lóbulos hepáticos , de hasta 30 mm en el segmento III.En el tercio superior del riñón derecho presenta lesión hipodensa, sin calcificaciones ni tabiques de 35 mm. Linfoadenopatía supraclavicular izquierda parcialmente visible, de 43mm. en la porción evaluable. Nódulos suprarrenales bilaterales, el mayor de 15mm, a derecha.
Impresión diagnóstica: Masa de aspecto neoplásico en el lóbulo inferior izquierdo asociado a linfoadenopatías mediastinicas e hilares.Linfoadenopatía supraclavicular izquierda. Nódulos pulmonares en lóbulo superior izquierdo, posible compromiso secundario. Derrame pleural izquierdo. Derrame pericárdico. Lesiones de aspecto quístico hepáticas y renal derecha. Nódulos suprarrenales, inespecíficos.